Hallazgos: Árbol traqueo-bronquial principal permeable. No se observa imágenes de condensación ni nódulos sospechosos. Opacidades reticulares y en vidrio esmerilado subpleurales en los segmentos superiores y basales posteriores de los lóbulos inferiores, asociadas a mínima dilatación bronquiolar, que persisten en adquisición en prono. No se observa panal. Superficies pleurales lisas, no se observa engrosamientos ni derrame. Aumento del contenido adiposo en el mediastino anterior, que se extiende a través de la cisura mayor izquierda, compatible con lipomatosis. Pericardio sin alteraciones. Corazón de tamaño normal. Grandes vasos mediastínicos de trayecto y calibre normales. No se observa linfonodos mediastínicos aumentados de tamaño. Pequeña hernia diafragmática posterior izquierda con contenido adiposo. Secuelas de fracturas costales bilaterales y fractura del arco posterior de la 5° costilla izquierda con signos de consolidación en evolución. Cambios degenerativos discales dorsales y leve acuñamiento anterior de cuerpos vertebrales dorsales medios, inferiores y lumbares superiores.
Impresión: Signos de enfermedad pulmonar intersticial leve. Secuelas de fracturas costales y acuñamientos vertebrales dorsales y lumbares.